TC de tórax
Hallazgos: Árbol tráqueo bronquial principal permeable. Múltiples nódulos sólidos y cavitados bilaterales. Se miden 4 de ellos de mayor tamaño ubicados en los siguientes segmentos: Apical del LSD: 11 mm. Lóbulo medio: 14 mm. (cavitado). Superior del inferior derecho: 11 mm. Basal lateral del LII: 21 mm. No se observa derrame pleural. Grandes vasos mediastínicos de calibre normal. Corazón de tamaño normal. Pericardio sin alteraciones. Linfonodos hiliares aumentados de tamaño. Esqueleto torácico sin alteraciones.
Impresión diagnóstica: Múltiples nódulos, algunos de ellos cavitados compatibles con metástasis. Adenopatías hiliares.